TC de tórax

Antecedentes clínicos:
Dolor torácico y síncope. Obs síndrome aórtico agudo.

Descripción de hallazgos:
Aorta torácica de trayecto y calibre conservado. Placas de ateroma en el cayado y aorta descendente. No hay evidencias de úlcera penetrante, hematoma aórtico o disección. Troncos supraaórticos permeables con placas de ateroma proximales, sin estenosis. Cámaras cardíacas de morfología y tamaño normal. La aurícula izquierda es prominente. Arterias coronarias de pequeño calibre, de nacimiento normal, sin imágenes sugerentes de estenosis. Ausencia de conexión entre el seno coronario y la aurícula derecha. El drenaje coronario se realiza por una vena que discurre al lado izquierdo del corazón y se dirige hasta el tronco braquiocefálico (vena cava izquierda persistente). Pequeña imagen venosa en posición interauricular que comunica la aurícula izquierda con el seno coronario y determina un shunt entre la aurícula izquierda y la derecha. Arteria pulmonar de calibre conservado. Tráquea y bronquios permeables, de calibre normal. Enfisema pulmonar de predominio paraseptal mayor en la regiones superiores. Banda atelectásica basales posteriores bilaterales. No se observan focos de condensación ni nódulos sospechosos. Índice pleurales normales, sin derrame.

Impresión:
Examen sin hallazgos sugerentes de un síndrome aórtico agudo. Aterosclerosis aórtica. Atresia del ostium del seno coronario con vena cava izquierda persistente que drena a la vena innominada. Fina comunicación entre la aurícula izquierda y el sistema de drenaje venoso coronario (variante de una CIA). Enfisema pulmonar. Banda atelectásicas posteriores bilaterales.